TC de tórax
Hallazgos: Árbol tráqueo-bronquial principal permeable. Grandes vasos mediastínicos de trayecto y calibre normal. Nódulo de 3 mm de diámetro en el segmento apicoposterior del lóbulo superior izquierdo. Nódulo de 4 mm de diámetro en el segmento superior del lóbulo inferior izquierdo. Nódulo de 3 mm de diámetro en el segmento apical del lobulo superior derecho. Nódulo subpleural de 6 mm de diámetro en el segmento basal anterior del lobulo inferior derecho. Imágenes aisladas de enfisema centrolobulillar. No se observa derrame pleural. No se observa linfonodos mediastínicos aumentados de tamaño. Corazón de tamaño normal. Aumento de tamaño de la glándula tiroides, de contorno nodular y estructura heterogenea, insinuandose en mediastino superior.
Impresión: Pequeños nódulos pulmonares de naturaleza indeterminada. Bocio intratorácico.